Tomografía computada de tórax

Hallazgos:
Vía aérea principal permeable. Discreta dilatación bronquial en el segmento medial del lóbulo medio. No se observa focos de condensación. Nódulo de 4 mm en el segmento medial del lóbulo medio (imagen 78). Dos pequeños nódulos de 2 mm en el mismo segmento. Dos pequeños nódulos paracisurales derechos calcificados, benignos. No se observa derrame pleural. Grandes vasos mediastínicos permeables y de calibre conservado. Placas de ateroma parietales aórticas, destacando una placa hipodensa en el arco aórtico que protruye hacia el lumen vascular. Corazón de tamaño normal. No se observa derrame pericárdico. Linfonodo paraesofágico derecho adyacente al diafragma de 7 x 14 mm que medía 8 x 21 mm en tomografía de abdomen de marzo de 2016. Reservorio subcutáneo pectoral derecho con catéter con extremo distal en aurícula derecha. Esqueleto torácico sin lesiones destructivas. Pequeños nódulos hipodensos tiroideos bilaterales.

Impresión:
Pequeños nódulos pulmonares en el lóbulo medio de naturaleza indeterminada. Linfonodo paraesofágico derecho de menor tamaño que en examen previo. Ateromatosis aórtica y de troncos supraaórticos, con placa de aspecto vulnerable en el arco aórtico. Bronquiectasias aisladas en lóbulo medio.